TC de tórax

Hallazgos:
Árbol traqueobronquial principal permeable. Dos lesiones nodulares lobuladas adyacentes a bronquio para el segmento medial del lóbulo medio (imagen 153, 162), que miden 12 y 8 mm respectivamente, no han presentado variación respecto al estudio previo Nódulo sólido de 6 mm en la língula (imagen153), sin cambios. Nódulo sólido de 2 mm en el segmento apicoposterior del lóbulo superior izquierdo (imagen 41), sin variación. No han aparecido otros nódulos de aspecto sospechoso ni focos de condensación. Grandes vasos mediastínicos de trayecto y calibre habitual. Corazón de tamaño normal, sin derrame pericárdico. No se observa linfonodos mediastínicos que midan más de 10 mm. Sin lesiones óseas de aspecto agresivo. Una pequeña lesión con densidad tejido adiposo de 18 mm en los músculos dorsales derechos, posiblemente lipoma. Secuela de fractura del cuerpo esternal.

Impresión:
Nódulos pulmonares bilaterales, estables.